TC de tórax
Descripción de hallazgos: Arbol tráqueo bronquial principal permeable. Grandes vasos mediastínicos sin alteraciones. No se observa linfonodos mediastínicos aumentados de tamaño. Cámaras cardíacas de tamaño normal. Calcificaciones en arterias coronarias. Insuflación pulmonar adecuada. No se observa nódulos ni masas pulmonares. Numerosas lesiones líticas en cuerpos vertebrales dorsales y costillas. En el lóbulo medio se identifica un pequeño nódulo de aproximadamente 2 mm. de diámetro. Pequeño engrosamiento nodular de aspecto inespecífico en la cisura menor.
Impresión: Imágenes compatibles con metástasis ósea. No se observa primario a nivel pulmonar. Pequeño nódulo pulmonar de naturaleza indeterminada en lóbulo medio.